HALLAZGOS: Árbol traqueo-bronquial principal permeable. Pulmones adecuadamente insuflados, sin imágenes de condensación ni nódulos. Superficies pleurales y pericardio sin alteraciones. Corazón de tamaño normal. Grandes vasos mediastínicos de trayecto y calibre normales. No se observan linfonodos mediastínicos aumentados de tamaño. A izquierda se observa fractura del arco posterior de T9, no desplazada significativamente, y parcial del arco posterior T8.
IMPRESIÓN: Fracturas de los arcos posteriores de T9 y T8 a izquierda. Resto de estudio sin hallazgos de significado patológico.